TC de tórax
Hallazgos: Vía aérea principal permeable. Tubo traqueal bien situado. Bandas atelectásicas en ambos lóbulos superiores y en segmento de la língula. Atelectasia completa de ambos lóbulos inferiores, sin cambios significativos. Leve derrame pleural bilateral, con drenaje pigtail ingresando entre 7 y 8 costillas izquierda. Grandes vasos mediastínicos de trayecto y calibre normal. Algunos linfonodos mediastínicos e hiliares levemente aumentados de tamaño. Corazón de tamaño normal. Como variante anatómica normal se observan 4 venas pulmonares derechas que drenan al atrio izquierdo. Esófago con sonda enteral en su interior, avanzada al abdomen.
Impresión: Atelectasia de los lóbulos inferiores, sin cambios significativos. Leve derrame pleural bilateral.